TC DE TÓRAX
HALLAZGOS: Árbol tráqueo-bronquial principal permeable, con un pequeño defecto a nivel de la cara posterior del tercio medio de la traquea, compatible con cambios postquirúrgicos. Persiste un leve engrosamiento posterior en relación a la región superior donde se encontraba la lesión. Grandes vasos mediastínicos de trayecto y calibre normal. Se observan algunas áreas parcheadas en vidrio esmerilado, en ambos pulmones. Condensación del segmento basal lateral del LID. Banda atelectásica subsegmentaria basal izquierda. No se observa derrame pleural. No se observa linfonodos mediastínicos aumentados de tamaño. Corazón de tamaño normal.
IMPRESIÓN DIAGNÓSTICA: Control de resección de tumor traqueal. Condensación basal derecha. Banda atelectásica subsegmentaria basal izquierda. Las áreas en vidrio esmerilado descritas en ambos pulmones son inespecíficas.